Descripción de hallazgos: Árbol tráqueo-bronquial principal permeable. No se observa imágenes de condensación. Algunos nódulos pulmonares bilaterales de hasta 3 mm. Pequeña imagen quística de 4 mm en segmento anterior del lóbulo superior derecho. Finas bandas atelectásicas en língula y lóbulos inferiores. No se observa derrame pleural. Grandes vasos mediastínicos de trayecto y calibre normales. Placas de ateroma parietales calcificadas en aorta y troncos supraaórticos. Corazón de tamaño normal. No se observa linfonodos mediastínicos aumentados de tamaño.
Impresión diagnóstica: Pequeños nódulos pulmonares bilaterales de naturaleza indeterminada. Atelectasias subsegmentarias en língula y lóbulos inferiores. Ateromatosis cálcica aórtica y de troncos supraaórticos.